Descripción de hallazgos: Árbol traqueo-bronquial principal permeable. No se observa imágenes de condensación. En el segmento apical del lóbulo superior derecho se observa nódulo sólido 19 x 16 mm, de bordes bien definidos, densidad homogénea, sin calcificaciones (73) ni tejido adiposo por esta técnica. Adyacente otro nódulo de 6 mm (67) sólido subpleural. Otros dos nódulos en el lóbulo inferior derecho de 5 y 9 mm respectivamente (193 y 225). Otros pequeños nódulos pulmonares derechos y en el segmento basal lateral del lóbulo inferior izquierdo de 3 mm. Atelectasia lineal en segmento basal posterior del lóbulo inferior derecho. Superficies pleurales y pericardio sin alteraciones. Corazón de tamaño normal. Extensa calcificación de arterias coronarias. Grandes vasos mediastínicos de trayecto y calibre conservado. Calcificaciones de arco aórtico y vasos supraaórticos. No se observa adenopatías mediastínicas. Esqueleto torácico sin lesiones traumáticas infiltrativas evidentes.
Impresión: Nódulos pulmonares derechos de naturaleza indeterminada, con lesión dominante en el lóbulo superior derecho, según lo descrito, pudiera ser de origen neoplásico. Ateromatosis aortocoronaria.